Hallazgos: Pulmones poco insuflados. Cánula de traqueostomía bien posicionada. Tráquea distal a la cánula y bronquios principales permeables. Aumento del derrame pleural bilateral, siendo actualmente moderado a derecha y leve a izquierda, sin signos de loculación. Asocia atelectasia casi completa del lóbulo inferior izquierdo y subsegmentarias del lóbulo medio y superior derecho. Se ha retirado el drenaje tipo pigtail derecho. Tenue vidrio esmerilado difuso y engrosamiento de los septos, de aspecto congestivo. Se han resuelto las opacidades nodulares centrolobulillares de tipo inflamatorio infeccioso. Corazón aumentado de tamaño, sin cambios. Mínimo derrame pericárdico. Dilatación de la arteria pulmonar, mide 35 mm. Escasas burbujas aéreas en el tronco de la pulmonar y en la aurícula derecha, posiblemente en contexto de cateterización. Adenopatías mediastínicas y cervicales bajas sin cambios. Vía venosa yugular derecha con extremo distal en vena cava superior. Sonda enteral avanzada infradiafragmática. Resto del estudio sin variaciones significativas.
Impresión: Resolución de las opacidades centrolobulillares de tipo inflamatorio infeccioso. Han reaparecido los signos congestión pulmonar. Aumento del derrame pleural bilateral, siendo moderado a derecha con atelectasia casi completa lobar inferior. Cardiomegalia y dilatación del tronco de la arteria pulmonar, sin cambios. Mínimo derrame pericárdico. Resto sin variaciones significativas.